Hallazgos: Árbol traqueo bronquial principal permeable. Tronco de la arteria pulmonar de calibre normal (2.7 cm). Se observan atelectasias pasivas de ambos lóbulos inferiores, secundario a derrame pleural bilateral moderado mayor a derecha. No observo masas pulmonares. Grandes vasos mediastínicos de calibre y trayecto habitual. Corazón aumentado de tamaño. Relación ventrículo derecho - ventrículo izquierdo menor a 1. Se observa tubo de drenaje pericárdico con extremo distal ubicado en situación retrocardíaca. Derrame pericárdico moderado, con enriquecimiento del pericardio con el medio de contraste. No se observan adenopatías mediastínicas a 10 mm.
Impresión: Derrame pericárdico moderado. Derrame pleural bilateral moderado, con atelectasia pasiva de ambos lóbulos inferiores.